Tomografía computada de tórax
Hallazgos: Artefacto de movimiento respiratorio, que limita la evaluación del parénquima pulmonar. Se logra buena opacificación de la arteria pulmonar y sus ramas. No se observan defectos de llene en el árbol arterial pulmonar compatibles con trombos. Tronco de la arteria pulmonar de 24 mm de diámetro. Cámaras cardiacas de tamaño conservado, con relación VD/VI < 1. Calcificación del plano valvular mitral. Calcificaciones aórticas en arco y porción descendente. Marcada elongación y tortuosidad de vasos supraaórticos. Calcificaciones en región axilar derecha y en relación trayecto vascular. No se observan linfonodos mediastínicos mayores de 10 mm. Linfonodo subcarinal calcificado. Superficies pleurales y pericardio sin alteraciones. Árbol traqueo-bronquial principal permeable. Secreciones traqueales. Bronquiectasias en lóbulos inferiores. Ascenso del hemidiafragma derecho. No se observan imágenes de condensación ni nódulos mayores de 4 mm. Esqueleto torácico sin lesiones infiltrativas evidentes.
Impresión: Examen sin evidencias de tromboembolismo pulmonar. Ateromatosis aórtica.